TC DE TÓRAX
HALLAZGOS: Árbol tráqueo-bronquial principal permeable. Pulmones sin imágenes de condensación. Persisten estables en tamaño los nódulos pulmonares bilaterales de hasta 5 mm. Superficies pleurales y pericardio sin alteraciones. Corazón de tamaño normal. Grandes vasos mediastínicos de trayecto y calibre normales. No se identifica linfonodos mediastínicos aumentados de tamaño. Esqueleto torácico sin lesiones óseas traumáticas ni infiltrativas evidentes.
IMPRESIÓN: Pequeños nódulos pulmonares bilaterales, sin cambios.